Hallazgos:
Tráquea y bronquios principales permeables. Algunas bronquiectasias cilíndricas hacia los segmentos basales de los lóbulos inferiores y en el lóbulo medio. No se observa focos de condensación. Nódulo calcificado de 3 mm basal, posterior izquierdo, benigno, sin cambios respecto a estudio previo. Nódulo de 3,5 mm en el segmento posterior del lóbulo superior derecho (imagen 96), también sin cambios. No se observa nódulos sospechosos. Bandas atelectásicas en el lóbulo medio. Superficies pleurales y pericárdica sin alteraciones. Grandes vasos mediastínicos de calibre y trayecto normales. No se identifica linfonodos mediastínicos mayores de 10 mm de diámetro menor. Algunos linfonodos axilares bilaterales levemente aumentados de tamaño hasta 20 mm. Corazón de tamaño normal. Esófago dilatado, con contenido alimentario en el lumen. Esqueleto torácico sin lesiones traumáticas ni destructivas evidentes.

Impresión diagnóstica:
Algunas bronquiectasias bilaterales. Bandas atelectásicas en el lóbulo medio. Dilatación esofágica, que puede estar en contexto de enfermedad de base.